INFORME DE TC DE TÓRAX

DESCRIPCIÓN DE HALLAZGOS:
Examen técnicamente adecuado, con buena opacificación de la aorta y sus ramas. Se explora dirigidamente la válvula aórtica, la cual es de morfología bicúspide, con una adecuada apertura en sístole. La valva anterior, de donde emergen ambas coronarias, presenta algunas calcificaciones. La valva posterior, no coronariana, no presenta calcificaciones. Se observa una estructura adherida al borde de la vailva antero-superior, hacia la región del ventrículo, compatible con una vegetación valvular de 12 mm. Engrosamiento perivalvular aórtico, sin imágenes de pseudoaneurismas o absceso perianular. Diametros: Anillo aórtico: 28 mm. Seno coronario: 40 mm. Unión sino-tubular: 32 mm. Aorta ascendente: 39 mm. Se observa en el istmo aórtico un área focal de disminución de calibre de hasta 19 mm, compatible con antecedente de coartación aórtica operada. No se observa aumento de calibre ni desarrollo de colaterales periaórticas. El tronco de la arteria pulmonar mide 25 mm de diametro. Corazón de tamaño normal, con el ventrículo izquierdo de paredes engrosadas. Árbol traqueo-bronquial principal permeable. Pulmones adecuadamente insuflados, sin imágenes de condensación ni nódulos. Mínimo enfisema, más evidente en el lóbulo superior derecho. Mínimo derrame pleural bilateral, mayor a derecha con atelectasia pulmonar adyacente. Linfonodos mediastínicos de tamaño normal. Esqueleto torácico sin lesiones. Hipodensidad en el espesor del bazo sospechoso de un infarto.

IMPRESIÓN:
Válvula Aortica bicúspide con una vegetación adherida al borde de la valva anterosuperior, compatible con una endocarditis. Signos inflamatorios perianulares, sin evidencias de absceso o pseudoaneurisma. Disminución de calibre en el istmo aórtico, sin estenosis, concordante con antecedente. Hipertrofia ventricular izquierda. Mínimo derrame pleural bilateral. Signos de infarto esplénico.